Tomografía computada de tórax

Hallazgos:
Tráquea y bronquios permeables, de calibre conservado. Pequeño foco de relleno alveolar en el segmento posterior del LS derecho y que se extiende hacia el lóbulo inferior, periférico, inespecífico. Leve aumento de atenuación en vidrio esmerilado de segmento superior del LID y aislados en el LII. Superficies pleurales normales, sin derrame. Grandes vasos del mediastino de trayecto y calibre conservado. Placas de calcio en la pared aórtica, troncos supraaórticos y arterias coronarias. Corazón de tamaño normal. Leve disminución de tamaño de linfonodos mediastínicos por ej el nódulo ubicado en la región paratraqueal derecha que medía 13, mide 12 mm y a la adenopatía subcarinal de 16 mm, actualmente mide 13 mm. Cambios degenerativos de columna. Catéter de hemodiálisis con extremo insinuado vena cava inferior.

Impresión:
Foco de relleno alveolar periférico en el pulmón derecho, inespecífico. Adenopatías mediastínicas e hiliares de leve menor tamaño que en el estudio anterior. Aterosclerosis aórtica y coronaria.